Informe de TC de tórax

Hallazgos:
Árbol tráqueo bronquial principal permeable. Parénquima pulmonar de estructura conservada, sin focos de condensación. Los nódulos periféricos del segmento basal anterior del LID, del segmento lateral de LM y lingular no presentan cambios con examen previo. Nódulo de 4mm en segmento basal posterior de LII. No se observa derrame pleural. Grandes vasos mediastínicos de calibre normal. Corazón de tamaño normal. Pericardio sin alteraciones. Linfonodo mediastinico superior, sin cambios con examen previo. Esqueleto torácico sin alteraciones.

Impresión diagnóstica:
Nódulos pulmonares sin cambios al comparar con examen previo. Linfonodo mediastinico superior sin variaciones.